TC de tórax

Hallazgos:
Árbol traqueo-bronquial principal permeable. Pulmones bien insuflados, atelectasia parcial del lóbulo medio y basal derecha en relación a ascenso del diafragma ipsilateral. Estabilidad en los tamaños de los nódulo lóbulo superior derecho el cual mide 2 mm (imagen 109) y del nódulo con atenuación en vidrio esmerialdo del segmento anterior del LSI que mide 5 mm (imagen 95). Disminución de tamaño del nódulo en relación a la cisura izquierda, mide 3 mm (imagen 186). Superficies pleurales y pericardio sin alteraciones. Corazón de tamaño normal. Grandes vasos mediastínicos de trayecto normal. Persiste drenaje de extremidad superior y hemitorax derecho por venas colaterales hasta la vena ácigos la cual drena normalmente en la vena cava superior. No se observa medio de contrate en vena subclavia derecha, Stent del tronco venoso izquierdo sin cambios respecto a estudio previo. Linfonodos mediastínicos de tamaño normal. Esqueleto torácico sin evidencias de lesiones traumáticas e infiltrativas.

Impresión diagnóstica:
Control de cáncer de colon, con nódulos pulmonares sin cambios. Parálisis diafragmática derecha. Oclusión crónica del eje venoso subclavio - tronco derecho, con flujo colateral.